Informe de TC de tórax
Descripción de hallazgos: Vía aérea principal permeable, traqueocele posterolateral derecho. Engrosamiento bronquial difuso. No se observa focos de condensación. Nódulo sólido pulmonar de 6 mm en segmento apical del lóbulo superior derecho, de centro hipodenso. Banda atelectásica del lóbulo medio. Enfisema paraseptal sustancial y centrolobulillar moderado. Superficies pleurales y pericárdica sin alteraciones. Grandes vasos mediastínicos de calibre conservado. Corazón de tamaño normal. Tiroides aumentada de tamaño, con nódulos bilaterales, el izquierdo con extensión intratorácica hasta el nivel del borde inferior del arco aórtico, de centro hipodenso, que desplaza la tráquea hacia la derecha y los troncos supraaórticos hacia la izquierda y anterior, concordante con la imagen descrita en radiografía. No se observan linfonodos mediastínicos mayores de 10 mm. Esqueleto torácico sin lesiones óseas destructivas evidentes.
Impresión diagnóstica: Nódulo pulmonar derecho de naturaleza indeterminada. Bocio nodular con extensión intratorácica a izquierda. Enfisema pulmonar.